Descripción de hallazgos: Examen técnicamente adecuado, con buena opacificación de la arteria pulmonar y sus ramas. Se observa defecto de llene a nivel de rama segmentaria del segmento basal posterior del LID, compatible con trombo. Tronco de la arteria pulmonar de 20 mm de diámetro, con relación VD/VI menor a 1. Grandes vasos mediastínicos sin alteraciones. Linfonodos mediastínicos de tamaño normal. Corazón de tamaño normal. Superficies pleurales y pericardio sin alteraciones. Árbol traqueo-bronquial principal permeable. Pulmones adecuadamente insuflados, sin imágenes de condensación ni nódulos. Esqueleto torácico sin lesiones.
Impresión: Examen compatible con tromboembolismo pulmonar de rama segmentaria del segmento basal posterior del LID, sin signos de sobrecarga ventricular ni hipertensión pulmonar.